Informe de TC de tórax
Hallazgos: Tráquea y bronquios de calibre normal, permeables. Disminución de volumen del LII, con aumento de los focos condensantes peribroncovasculares y vidrio esmerilado. Persiste leve vidrio esmerilado en LM, sin cambios. Se ha agregado además foco condensante peribroncovascular en segmentos del lóbulo inferior derecho asociado a parénquima respetado central. No hay evidencias de derrame pleural. Corazón de tamaño y configuración normales. Arteria pulmonar de calibre normal de 28 mm. Aorta de calibre y trayecto normales, con placa ateroma calcificadas en el cayado. Vena cava superior permeable. Tronco vasculares supraaórticos sin variación. No se han agregado adenopatías en mediastino ni axilares. Persiste pequeña hernia hiatal, sin variación. No se han agregado lesiones óseas destructivas.
Impresión: Compromiso intersticial parenquimatoso pulmonar asociado foco de condensación peribroncovasculares en ambos lóbulos inferiores que evidencian progresión respecto del control previo. Puede corresponder a neumonía organizada de acuerdo a antecedentes clínicos. Resto sin variación.